TOMOGRAFÍA COMPUTADA DE TÓRAX
HALLAZGOS: Árbol traqueo bronquial principal permeable. No se observa nódulos de aspecto sospechoso ni focos de condensación. Superficie pleural y pericardio sin alteraciones. Corazón de tamaño normal. Grandes vasos mediastínicos de trayecto de y calibre normal. No observo linfonodos mayores a 10 mm. Esqueleto torácico sin lesiones óseas traumáticas ni destructivas. Cambios postquirúrgicos de mastectomía izquierda. Calcificaciones en mama derecha.
IMPRESIÓN: Estudio sin evidencia de diseminación torácica.